TC de tórax

Hallazgos:
Corazón y vasos mediastínicos de calibre y trayecto conservados. No observo adenopatías mediastínicas. Tráquea y bronquios principales permeables, opacidad hipo ventilatoria basal en ambos lóbulos inferiores. No observo foco de consolidación parenquimatosa evidente. Nódulo de 4 mm en lóbulo superior derecho (imagen 34) no evidente en estudio previo. persiste compromiso esquelético difuso caracterizado por esclerosis parcheada, sin cambios.

Impresión diagnóstica:
Pequeño nódulo pulmonar de reciente aparición. Atelectasia pasiva de lóbulos inferiores. Extenso compromiso esquelético metastásico.